TC de tórax

Hallazgos:
Adecuado contraste de arteria pulmonar y ramas principales. Persisten finas imágenes lineales hipodensas en ramas segmentarias bilaterales y un trombo en rama para los segmentos basales del lóbulo inferior derecho, con disminución abrupta del calibre de las ramas segmentarias hacia distal a nivel apical del lóbulo superior derecho, segmentos basales del lóbulo inferior derecho y segmento ápico posterior del lóbulo superior izquierdo, ya presentes en examen previo. Tronco de la arteria pulmonar de calibre normal, mide 28 mm. Corazón de tamaño conservado, sin embargo la relación VD - VI es mayor a 1. No se observa derrame pericárdico. Aorta torácica de calibre normal. Linfonodos mediastínicos normales. Vía aérea principal permeable. No se observa focos de condensación. La imagen cavitada y las bronquiectasias del lóbulo superior derecho han disminuido de tamaño. Persisten bandas atelectásicas bilaterales, de leve menor cuantía que en examen previo. No se observa derrame pleural. Esqueleto torácico sin lesiones destructivas. Nódulo suprarrenal izquierdo de 22 mm, con densidad de menos UH, posiblemente adenoma, sin cambios significativos.

Impresión:
Signos de tromboembolismo pulmonar crónico, sin cambios significativos. Resto del estudio sin variaciones.